TOMOGRAFÍA COMPUTADA DE TÓRAX
HALLAZGOS: Árbol traqueo bronquial principal permeable, con algunas secreciones bronquiales. No se observan nódulos de aspecto sospechoso. Superficies pleurales, sin alteraciones. Corazón de tamaño normal. Dispositivo marcapasos con electrodos en aurícula y ventrículo derecho. Leve dilatación de la aorta ascendente, mide 42 mm de diámetro. Resto de los vasos mediastínicos de trayecto y calibre conservados. Ateromatosis aorto coronaria y de los vasos supra aórticos, sin cambios. No se observan linfonodos mediastínicos aumentados de tamaño. Leve ascitis perihepática. La imagen nodular hipodensa yuxtadiafragmática derecha no presenta cambios significativos. En RM previa se demostró que corresponde a un quiste del domus hepático. No se observa lesiones óseas.
IMPRESIÓN: Quiste del domus hepático. Ateromatosis aórto coronaria. Ascitis perihepática.